Informe de TC de tórax
Hallazgos: Árbol traqueo-bronquial principal permeable. Persisten fenómenos atelectásicos del segmento posterior del LSD, segmento lingular y basal posterior del LID y LII. Han aparecido tenues opacidades en vidrio esmerilado en el segmento posterior del LSD. Ha desaparecido el nódulo del LSD visto en examen previo. No se observan nuevos focos de condensación. Superficies pleurales y pericardio sin alteraciones. Corazón de tamaño normal. Grandes vasos mediastínicos de trayecto y calibre normales. Linfonodos subcarinal de 10 mm. Algunos linfonodos hiliares bilaterales de hasta 9 mm. Fractura antigua del 4° arco costal posterior derecho. Metástasis esqueléticas osteoblásticas difusas, sin cambios.
Impresión diagnóstica: Tenue vidrio esmerilado en el lóbulo superior derecho, que puede ser de origen inflamatorio. Fenómenos atelectásicos del LSD, língula y lóbulos inferiores. Linfonodos hiliares levemente aumentados de tamaño. Metástasis óseas.